TC de tórax
Hallazgos: Tráquea y bronquios principales permeables. No se observan focos de condensación ni nódulos sospechosos. Leve derrame pleural bilateral. No se observa derrame pericárdico. Corazón de tamaño normal. Calcificación de arterias coronarias. Calcificación parcial del anillo valvular mitral Disminución del calibre y ausencia de flujo de la vena cava superior, con múltiples colaterales venosas hacia la vena ácigos-VCI, a nivel mediastínico e hiliar derecha. Colaterales venosas en la pared anterior torácica. Resto de grandes vasos mediastínicos de trayecto y calibre normales. No se observa linfonodos mediastínicos aumentados de tamaño. Esqueleto torácico sin lesiones traumáticas ni destructivas.
Impresión: Leve derrame pleural bilateral. Trombosis crónica de vena cava superior. Ateromatosis coronaria.